Tomografía computada de tórax
Hallazgos: Vía aérea principal permeable. No se observan focos de condensación. Nódulos sólidos subpleurales ovalados de hasta 7 mm el segmento apical del lóbulo superior derecho y apicoposterior del lóbulo superior izquierdo (imágenes 55 y 76), sin variaciones significativas, posiblemente linfonodos intrapulmonares. No han aparecido otros nódulos pulmonares. Superficies pleurales y pericardio sin alteraciones. Corazón de tamaño normal. Calcificaciones en arterias coronarias. Grandes vasos mediastínicos de trayecto y calibre normales. Algunas placas de ateroma calcificadas en el arco aórtico y aorta descendente.. No se observan linfonodos mediastínicos mayores a 10 mm. Esqueleto torácico sin lesiones óseas de aspecto agresivo ni infiltrativo. Pequeña exostosis en la cara interna del arco posterior de la 10º costilla derecha, benigna. Esófago parcialmente distendido, con contenido hidroaereo.
Impresión diagnóstica: Estudio sin evidencia de diseminación torácica. Ateromatosis aortocoronaria.